TC de tórax
Hallazgos: Vía aérea principal permeable. Engrosamiento de pared de bronquios segmentarios. Enfisema centrolobulillar moderado bilateral mayor en segmentos superiores. Atelectasia parcial en el lóbulo inferior derecho con compromiso principalmente del segmento posterior. Cambios cicatriciales en el segmento apicoposterior del lóbulo superior izquierdo asociado a pequeños granulomas calcificados. No se observa condensación. Superficies pleurales y pericárdicas sin alteraciones. No hay derrame pleural. Grandes vasos mediastínicos de trayecto normal. La aorta ascendente mide 31 mm. y la descendente mide 29 mm. El tronco de la arteria pulmonar mide 28 mm. Calcificaciones parietales aórticas y en arterias coronarias. No se observan adenopatías mediastínicas. Lóbulo tiroídeo derecho presenta 2 calcificaciones, la mayor mide 3 mm. Espondilosis dorso-lumbar multisegmentaria.
Impresión diagnóstica: Enfisema pulmonar moderado. Leves cambios cicatriciales en el lóbulo superior izquierdo. Atelectasia parcial basal derecha. Arterioesclerosis aórtica y coronaria.